TC de tórax

Hallazgos:
Árbol tráqueo-bronquial permeable. Pulmones bien insuflados, sin imágenes de condensación. Persiste nódulo pulmonar sólido en el segmento posterior del lóbulo superior izquierdo de 5 mm, adyacente a la cisura con una pequeña burbuja aérea en su interior, sin cambios (imagen 65). Nódulo pulmonar sólido de 2 mm en el lóbulo inferior izquierdo, sin cambios (imagen 93). No se observa derrame pleural. Grandes vasos mediastínicos de trayecto y calibre normal. Corazón de tamaño normal. Pericardio sin alteraciones. No se observan linfonodos aumentados de tamaño, algunos hiliares izquierdos calcificados. Esqueleto torácico sin lesiones.

Impresión:
Nódulos pulmonares en control, sin cambios.